Tomografía computada de tórax
Descripción de hallazgos: Tráquea y bronquios permeables y de calibre normal. En el segmento apical del lóbulo superior derecho se observa un nódulo de 3 mm de diámetro, no calcificado y en el segmento anteromedial del lóbulo inferior izquierdo un nódulo de 4 mm. Además se observan algunos granulomas calcificados en ambos lados y una opacidad nodular en el lóbulo superior paracisural de 5 mm, parcialmente calcificada. En el mediastino los grandes vasos presentan configuración y calibre conservado. Ateromatosis aórtica. Corazón de tamaño normal. Leve a moderado derrame pericárdico. Linfonodos mediastínicos de tamaño normal. En la región anterior del mediastino por delante de la aorta ascendente se observa una formación nodular, de 2.3 x 1.6 cm, con densidad de partes blandas, que posiblemente corresponde al timo aumentado de tamaño.
Impresión: Pequeños nódulos pulmonares de aspecto tomográfico indeterminado. Moderado derrame pericárdico. Lesión nodular de partes blandas en el mediastino anterior, que puede corresponder a una neoplasia tímica (timoma).